INFORME DE TC DE TÓRAX

ANTECEDENTES:
Neoplasia vía biliar distal.

HALLAZGOS:
Tráquea y bronquios permeables. No se observan focos de condensación o nódulos sospechosos. Bandas atelectásicas basales bilaterales. Superficies pleurales normales. Aorta torácica y arteria pulmonar de calibre conservado. Corazón de tamaño normal. Linfonodos paratraqueal derecho levemente aumentado de tamaño, mide 11 mm. El resto de la linfonodos de tamaño normal. Estructura ósea sin lesiones.

IMPRESIÓN:
Examen sin hallazgos sugerentes de diseminación en el tórax.